Tomografía computada de tórax
Descripción de hallazgos: Pulmones hipoinsuflados. En las regiones superiores las opacidades pulmonares permanecen sin variaciones significativas. En el segmento anterior del lóbulo superior izquierdo donde se observaba un compromiso reticular actualmente se aprecia una condensación periférica. También se ha agregado una condensación en el lóbulo medio, periférica y con broncograma aéreo. Ha disminuido la condensación en segmento superior del lóbulo inferior derecho. Ha disminuido la condensación en el lóbulo inferior izquierdo. No se observa derrame pleural. Grandes vasos de configuración y calibre conservado. No se observa linfonodos hiliares o mediastínicos aumentados de tamaño.
Impresión: Control neumonia organizada con disminución de condensación en el lóbulo inferior izquierdo y aparición de leve condensación en lóbulo superior izquierdo y lóbulo medio.